Tomografía computada de tórax
Hallazgos: Examen técnicamente limitado por artefacto de movimiento. En estas condiciones: Árbol traqueo-bronquial principal permeable. Hemidiafragma izquierdo ascendido. Atelectasias subsegmentarias bibasales. No se identifican imágenes de condensación ni nódulos mayores de 6 mm. Mínimo derrame pleural izquierdo, con densidad de 0 UH. No se observa derrame pleural a derecha. Superficie pleural y pericardio sin alteraciones. Corazón de tamaño normal. Grandes vasos mediastínicos de trayecto y calibre normales. Ateromatosis calcificada aórtica. No se observan linfonodos mediastínicos aumentados de tamaño. Posibles fracturas no reciente del arco anterior desde la 3 a la 6 costilla izquierdas. Signos de espondilosis dorsal.
Impresión diagnóstica: Posibles fracturas de aspecto no reciente, desde la tercera a la sexta arco costal izquierdos. Mínimo derrame pleural izquierdo. Atelectasias subsegmentarias bibasales. Ascenso del hemidiafragma izquierdo.